HALLAZGOS:
Árbol tráqueo bronquial principal permeable. Grandes vasos mediastínicos de trayecto y calibre normal. Pulmones adecuadamente insuflados. En el segmento basal posterior del lóbulo inferior derecho se observa una banda atelectásica subsegmentaria asociado a una opacidad nodular subpleural de 36 mm (previamente 19 mm), presenta confluencia e Incurvación de estructuras broncovasculares cercanas. Persiste atelectasia subsegmentaria a nivel de la língula. Nódulos pulmonares sin cambios respecto a exámenes previos. No se observa derrame pleural ni neumotórax. No se observan linfonodos mediastínicos aumentados de tamaño. Corazón de tamaño normal. No se observa derrame pericárdico.

IMPRESIÓN DIAGNÓSTICA:
Nódulos pulmonares de naturaleza indeterminada, sin cambios respecto a exámenes previos. Bandas atelectásicas bibasales de aspecto cicatricial. En segmento basal posterior derecho una lesión sugerente de atelectasia redonda ha aumentado levemente de tamaño.